Tomografía computada de tórax
Descripción de hallazgos: Árbol traqueo-bronquial principal permeable. Se observan algunos tapones mucosos. Pulmones sin imágenes de condensación. Nódulo del segmento medial del lóbulo medio de 44 mm (imagen 138), persiste opacidad nodular de la língula (imagen 216), ambos sin cambios. No han aparecido nuevos nódulos mayores de 5 mm. Pequeños nódulos calcificados, benignos, sin cambios Densidades lineales subpleurales en el segmento anterior de lóbulo superior derecho, inespecíficas, sin cambios. Superficies pleurales y pericardio sin alteraciones. Corazón de tamaño normal. Ateromatosis aórtica y de vasos supraaórticos. Arteria vertebral izquierda nace del arco aórtico. No se observan linfonodos mediastínicos mayores de 10 mm. Leve espondilosis dorsal. Esqueleto torácico sin lesiones traumáticas ni infiltrativas. Reservorio de quimioterapia en región pectoral derecha, con catéter con extremo distal en aurícula derecha. Pequeña hernia hiatal por deslizamiento.
Impresión: Examen sin hallazgos sugerentes de diseminación metastásica. Nódulo pulmonar derecho estable. Ateromatosis aórtica y de los vasos supraaórticos.